Informe de TC de tórax

Descripción de hallazgos:
Traquea y bronquios permeables, de calibre conservado. Tenue de enfisema centrolobulillar mayor de los lóbulos superiores. No se observan focos de condensación ni nódulos sospechosos. Pequeños granulomas calcificados derechos. Superficies pleurales normales, sin derrame. Grandes vasos del mediastino de trayecto y calibre normal. Calcificaciones parietales aórticas, de troncos supraaórticos y arterias coronarias. Corazón de tamaño normal. No se observan linfonodos hiliares o mediastínicos aumentados de tamaño. No se observa lesiones óseas. Hernia hiatal por deslizamiento. Abundante ascitis.

Impresión:
Enfisema pulmonar. Aterosclerosis aórtica y coronaria. Hernia hiatal. Abundante ascitis.